TC de tórax
Descripción de hallazgos: Tráquea y bronquios principales permeables. Múltiples nódulos pulmonares sólidos de distribución al azar de distribución bilateral, los mayores de hasta 35 mm. en el lóbulo inferior izquierdo, algunos de ellos ejerciendo efecto de masa sobre bronquios segmentos y subsegmentarios. Bandas atelectásicas en bases pulmonares. No se observa derrame pleural. Grandes vasos mediastínicos permeables y de calibre normal. Linfonodos mediastínicos paratraqueales superiores e inferiores, para aórticos, subcarinales e hiliares bilaterales, de centro hipodenso, algunos dispuestos en conglomerado alcanzando un diámetro de hasta aproximadamente 45 mm. Cámaras cardíacas de tamaño conservado. Masa de partes blandas parcialmente calcificada en relación al tercer arco costal anterior derecho, que mide 18 mm. Múltiples imágenes nodulares en el tejido adiposo subcutáneo de la pared torácica anterior y posterior, de hasta 10 mm.
Impresión: Nódulos pulmonares bilaterales compatibles con implantes secundarios. Adenopatías mediastínicas e hiliares bilaterales. Masa costal anterior derecha y nódulos subcutáneos de la pared torácica compatibles con compromiso secundario.